Hallazgos: Árbol traqueo-bronquial principal permeable. Dilatación de la tráquea y bronquios fuentes. Extensas bronquiectasias varicosas centrales. Bronquiectasias y bronquiolectasias por tracción en ambas bases pulmonares, asociadas a retículo intralobulillar. Engrosamientos pleuroparenquimatosos en los lóbulos superiores y en las regiones medias de ambos pulmones. Destaca una condensación periférica en el lóbulo superior izquierdo de mayor tamaño, con algunas calcificaciones en su espesor, que se acompaña de vidrio esmerilado. También hay áreas de vidrio esmerilado y focos de relleno alveolar peribroncovasculares en el lóbulo inferior izquierdo. Extensa panalización y quistes pulmonares de lóbulos inferiores, mayor a derecha. Calcificaciones en el LII. Líquido pleural laminar izquierdo. Pericardio sin alteraciones. Corazón de tamaño normal. Grandes vasos mediastínicos de trayecto y calibre normales. La arteria pulmonar mide 30 mm. No se observa linfonodos mediastínicos aumentados de tamaño. Esqueleto torácico sin lesiones agresivas. Espondilosis multisegmentaria.
Impresión diagnóstica: Hallazgos compatibles con fibroelastosis pleuropulmonar asociada a fibrosis pulmonar con patrón de neumonía intersticial usual (UIP). Bronquiectasias bilaterales. Condensaciones y vidrio esmerilado pulmonares izquierdos que pueden ser de origen inflamatorio - infeccioso sobreagregado. Derrame pleural laminar izquierdo.